TC de tórax

Descripción de hallazgos:
Árbol traqueo-bronquial principal permeable. Pulmones adecuadamente insuflados, sin imágenes de condensación Se identifican los siguientes nódulos sólidos: Nódulo de base pleural, de 5mm en segmento superior de LID Nódulo de 3 mm adyacente a la cisura mayor derecha y otros dos, menores de 4mm en cisura izquierda. Nódulo de 3 mm adyacente a la pleura del segmento superior de LII Nódulo de base pleural, de 5 mm en segmento basal posterior izquierdo. Nódulo de 2 mm adyacente a la pleura del segmento basal lateral izquierdo. Superficie pericardica sin alteraciones. Corazón de tamaño normal. Grandes vasos mediastínicos de trayecto y calibre normales. El tronco de la arteria pulmonar mide 23mm No se observan linfonodos mediastínicos aumentados de tamaño. Esqueleto torácico sin lesiones. Area densa irregular asimétrica en la mama izquierda.

Impresión:
Pequeños nódulos pulmonares de naturaleza indeterminada.